INFORME DE TC DE TÓRAX
HALLAZGOS: Árbol traqueo-bronquial principal permeable. Engrosamiento de las paredes bronquiales y fenómenos de impactación mucosa de la vía aérea periférica. Extenso enfisema centrolobulillar difuso, de predominio en segmentos medios y superiores y áreas de enfisema paraseptal apical y algunas bulas, la mayor ubicada en língula de 40 mm. Nódulos en el segmento apical del LSD de 3 y 4 mm (IM 33 y 34) sin cambios; Dos nódulos en el segmento lateral del LM de 5 mm (IM119) y 2 mm (IM108), sin cambios. Nódulo en el segmento superior del LID de 4 mm (IM92), sin cambios. Nódulo de 4 mm en el segmento inferior de la língula (IM124) Opacidad nodular en el segmento posterior del LII de 5 mm (IM150), no visualizada en examen previo. No se observa derrame pleural. Pericardio sin alteraciones. Corazón de tamaño normal. Grandes vasos mediastínicos de trayecto y calibre normales. El tronco de la arteria pulmonar mide 28 mm. la raíz de la Aorta mide 30 mm. No se observan linfonodos mediastínicos aumentados de tamaño. Esqueleto torácico sin lesiones.
IMPRESIÓN: Control de nódulos pulmonares de aspecto indeterminado, uno de ellos no visible en examen previo y el resto estable en tamaño. Severo enfisema pulmonar.